Tomografía computada de tórax

Hallazgos:
Árbol traqueo-bronquial principal permeable. Desplazamiento de la tráquea y del esófago hacia la izquierda por gran nódulo tiroideo derecho de 47 x 48 mm, heterogéneo, predominantemente hipodenso, con algunas calcificaciones en su interior. Pulmones sin imágenes de condensación ni nódulos mayores de 4 mm. Superficies pleurales y pericardio sin alteraciones. Corazón de tamaño normal. Grandes vasos mediastínicos de calibre y trayecto normales. No se observa linfonodos mediastiínicos mayores de 10 mm. Adenopatías cervicales inferiores derechas que miden hasta 19 mm, con algunas pequeñas calcificaciones en su interior. Esqueleto torácico sin lesiones traumáticas ni infiltrativas. Imagen calcificada adyacente al antro gástrico, que podría corresponder a un linfonodo calcificado.

Impresión diagnóstica:
Examen sin hallazgos sugerentes de diseminación torácica. Masa tiroidea derecha y adenopatías cervicales inferiores derechas, en relación con diagnóstico de referencia.